Tomografía computada de tórax
Hallazgos: Árbol traqueo-bronquial principal permeable. Pulmones sin imágenes de condensación, Los pequeños nódulos calcificados menores de 2 mm y el nódulo de la cisura menor, no presentan variaciones. La opacidad nodular en vidrio esmerilado descrita en el segmento posterior del LSD ha regresado. Superficies pleural y pericárdica sin alteraciones. Corazón de tamaño normal. Grandes vasos mediastínicos de calibre y trayecto conservados. No se observa linfonodos mediastínicos aumentados de tamaño. Esqueleto torácico sin lesiones destructivas ni infiltrativas evidentes. Nódulo tiroideo izquierdo hipodenso, sin cambios. Nódulo calcificado subcutáneo de la región pectoral derecha, de 9 mm, sin variaciones. Reservorio de quimioterapia pectoral derecho, con catéter cuyo extremo distal se ubica en vena cava superior.
Impresión diagnóstica: Examen sin evidencias de diseminación torácica. Resto del estudio sin cambios significativos.